Hallazgos:
No se logró adecuado contraste de la arteria pulmonar por extravasación del medio de contraste, lo que limita su evaluación. En estas condiciones: Aparente defecto de llene que compromete la arteria para el LID y sus ramas para los segmentos basal anterior y posterior. Tronco de la arteria pulmonar de 26 mm de diámetro. Cámaras cardiacas de tamaño conservado, con relación VD/VI < 1. Grandes vasos mediastínicos sin alteraciones. No se observan linfonodos mediastínicos aumentados de tamaño. Superficies pleurales y pericardio sin alteraciones. Árbol traqueo-bronquial principal permeable. Opacidades subpleurales, secundarias a hipoinsuflación. No se observan imágenes de condensación ni nódulos sospechosos. Atelectasias subsegmentarias bibasales. Esqueleto torácico sin lesiones traumáticas ni infiltrativas evidentes.

Impresión diagnóstica:
Examen limitado por escasa opacificación de la arteria pulmonar. Hallazgos sugerentes de tromboembolismo pulmonar de rama principal y segmentarias para el LID, sin signos de sobrecarga ventricular.